INFORME DE TC DE TÓRAX

DESCRIPCIÓN DE HALLAZGOS:
Elongación del segmento del arco aórtico entre la arteria carótida primitiva y la arteria subclavia izquierda. No se observa reestenosis en zona de coartación operada. No se observa vasos colaterales dilatados. Medidas de la aorta: Segmento Diámetros (mm) Anillo valvular aórtico 22 Porción sinusal 41 x 38 x 36 Unión sino-tubular 33 x 32 Aorta ascendente 30 x 29 Arco aórtico transverso (entre carotida y AS izq) 28 x 28 Istmo 23 x 22 Aorta descendente proximal 26 x 25 Aorta a la altura del tronco celíaco 20 x 19 Aorta a la altura de la arteria mesentérica superior 17 x 18 Aorta a la altura de las arterias renales 16 x 16 En relación a los elementos de la prótesis aortica no se observa imágenes hipodensas que sugieran pannus, calcificaciones, ni otras alteraciones tomográficas. Tronco de la arteria pulmonar de diámetro normal, de 27 mm. No hay imágenes de tromboembolismo. Corazón aumentado de tamaño, hipertrofia concéntrica del VI (septo de 14 mm) . Suturas metálicas del esternon, continuas. Linfonodos mediastínicos de tamaño normal. Superficies pleurales y pericardio sin alteraciones. Árbol traqueo-bronquial principal permeable. Pulmones adecuadamente insuflados, sin imágenes de condensación ni nódulos mayores a 4 mm. Esqueleto torácico sin lesiones traumáticas ni destructivas. Marcapaso en región pectoral izquierda con electrodos continuos con sus extremos distales en AD y VD.

IMPRESIÓN DIAGNÓSTICA:
Control de reemplazo de válvula aórtica, sin evidencia tomográfica de complicación. Dilatación de la porción sinusal de la raíz aórtica, diámetro máximo 41 mm , lo que representa estabilidad con respecto a tomografía previa. Hipertrofia del ventrículo izquierdo.